Hallazgos:
Vía aérea principal permeable. No se observa imágenes de condensación. Los nódulos de 3 mm del segmento ápico-osterior del lóbulo superior izquierdo y el de 4 mm del segmento basal lateral del lóbulo inferior izquierdo no muestran variaciones. No se observa derrame pleural. Grandes vasos mediastínicos de trayecto y calibre conservados, con algunas placas de ateroma parcialmente calcificadas en la aorta. Corazón de tamaño normal. No se observa linfonodos mediastínicos mayores de 10 mm. Nódulo hipodenso tiroídeo izquierdo de 14 mm. Reservorio de quimioterapia en la pared torácica izquierda con catéter con extremo en vena cava superior.

Impresión diagnóstica:
Nódulos pulmonares izquierdos de naturaleza indeterminada sin cambios respecto a estudio previo. Nódulo tiroídeo izquierdo.